TC DE TÓRAX
HALLAZGOS: Vía aérea principal permeable. Ascenso del hemidiafragma derecho. Condensación y atelectasia basal derecha. Bandas atelectásicas bibasales. Escaso derrame pleural bilateral, mayor a derecha; de mayor cuantía que en examen anterior. Grandes vasos mediastínicos de trayecto y calibre normales. El tronco de la arteria pulmonar mide 22 mm. Aorta ascendente mide 25 mm., y su porción descendente mide 20mm. Corazón de tamaño normal. Leve derrame pericárdico. No se observan linfonodos mediastínicos mayores de 10 mm. Cambios post quirúrgicos en esófago distal. Reservorio de quimioterapia en la pared torácica anterior izquierda con catéter con extremo en vena cava superior, actualmente sin imágenes sugerentes de trombos en su trayecto.
IMPRESIÓN: Ascenso del hemidiafragma derecho. Condensación y atelectasia basal derecha. Derrame pleural laminar bilateral. Leve derrame pericárdico